TC DE TÓRAX

ANTECEDENTES CLÍNICOS:
Estenosis aórtica.

DESCRIPCIÓN DE HALLAZGOS:
Válvula aórtica bicúspide por fusión de velos coronarios izquierda-derecha. Importante esclerosis valvular cálcica aórtica, con score de calcio de 7700 UA aproximadamente. Aterosclerosis aórtica. Dilatación de aorta ascendente. Troncos supraaórticos permeables de calibre normales. La medidas de la aorta son las siguientes: Plano valvular aórtico: 27 mm. Seno de Valsalva: 35 mm Unión sino tubular: 32 mm. Ascendente: 47 mm. Cayado. 30 mm. Descendente: 24 mm. El nacimiento de las arterias coronarias es normal. Algunas placas de ateroma en el territorio coronario izquierdo. Arteria pulmonar de calibre conservado. Corazón con hipertrofia ventricular izquierda simétrica. Tracto de salida VI de amplitud normal. Aurícula izquierda de tamaño normal. Pericardio con escaso líquido laminar Linfonodos mediastínicos e hiliares de tamaño normales. Tráquea y bronquios de calibres conservados. No se identifican áreas de condensación ni lesiones nodulares pulmonares. No se observan lesiones óseas. Quistes renales.

IMPRESIÓN DIAGNÓSTICA:
Válvula aórtica biicúspide con importantes cambios degenerativos. Dilatación de la aorta ascendente. Hipertrofia ventricular izquierda. Leve ateromatosis aorto coronaria.